TC de tórax

Descripción de hallazgos:
Árbol traqueo-bronquial principal permeable. No se observan focos de condensación ni han aparecido nódulos pulmonares sospechosos. Discreto retículo periférico y mínimo vidrio esmerilado en las bases pulmonares, que disminuyen parcialmente en adquisición en prono. Las finas densidades lineales subpleurales en ambas bases, se mantienen sin cambios. No se aprecia panal. Superficies pleurales y pericardio sin alteraciones. Corazón de tamaño normal. Grandes vasos mediastínicos de calibre y trayecto conservado. No se observan adenopatías mediastínicas, axilares ni hiliares. Esqueleto torácico sin lesiones agresivas evidentes.

Impresión:
Estudio sin evidencia de diseminación torácica. Incipiente compromiso pulmonar intersticial, sin caracteres de especificidad y de extensión limitada, estable. Resto del estudio sin nuevos hallazgos.